Tomografía computada de tórax
Descripción de hallazgos: Aorta torácica de calibre y trayecto conservados en todos sus segmentos, sin imágenes de disección, estenosis, úlceras ni hematomas. Placas de ateroma parcialmente calcificados del arco aórtico, arterias coronarias y en menor cuantía de los vasos supraaórticos. Medidas de la aorta: Segmento Medida (mm) Anillo valvular aórtico 26 Porción sinusal 37 Unión sino-tubular 25 Aorta ascendente 28 Arco aórtico transverso 25 Arco aórtico distal 22 Istmo 23 Aorta descendente 19 Aorta infradiafragmática 19 Aorta a la altura del tronco celíaco 18 Aorta a la altura de la arteria mesentérica superior 17 Aorta a la altura de las arterias renales 16 Aorta infrarrenal 15 Tronco de la arteria pulmonar de 21 mm de diámetro. Corazón de tamaño aumentado de forma global. Leve engrosamiento difuso del pericardio. Linfonodos mediastínicos de tamaño normal. Superficies pleurales sin alteraciones. Árbol traqueo-bronquial principal permeable. No se identifican nódulos de aspecto sospechoso. Atelectasias subsegmentarias y pequeños focos de condensación de aspecto atelectásico en ambos lóbulos inferiores con una imagen de aspecto quístico de 12 mm en el segmento basal posterior a izquierda. Banda parenquimatosa apical derecha, con escaso enfisema paraseptal adyacente, de aspecto residual. Esqueleto torácico sin lesiones.
Impresión diagnóstica: Estudio sin evidencias de síndrome aórtico agudo. Cardiomegalia global, asociada a leve engrosamiento pericárdico difuso, el que pudiese determinar algún grado de fenómeno restrictivo. Ateromatosis aórtica, de vasos supraaórticos y de arterias coronarias.